TC de tórax

Descripción de hallazgos:
Examen con artefacto de movimiento, en estas condiciones Árbol traqueo-bronquial principal permeable. No identifico imágenes de condensación ni nódulos sospechosos. Leve derrame pleural bilateral, mayor a derecha, asociado a atelectasias pasivas. Corazón de tamaño normal. Pericardio fino. Grandes vasos mediastínicos de trayecto y calibre normales. Ateromatosis aórtica. No se observan linfonodos mediastínicos aumentados de tamaño. Esqueleto torácico sin lesiones de aspecto agresivo. Fracturas antiguas de la cabeza humeral izquierda y del esternón. Severa disminución de altura de los cuerpos vertebrales de T8 y T12.

Impresión:
Leve derrame pleural bilateral, mayor a derecha. Ateromatosis aórtica.